TC de tórax

Descripción de hallazgos:
Mastectomía izquierda. Opacidades lineales en vértice de pulmon izquierdo, asociado a disminución de volumen y bronquiectasias de tracción compatible con secuelas de neumonitis actínica. Nódulo pulmonar calcificados en base derecha sin cambios Árbol tráqueo-bronquial principal permeable. Grandes vasos mediastínicos de trayecto y calibre normal. Calcificaciones parietales en arco aortico. No se observa linfonodos mediastínicos aumentados de tamaño. Corazón de tamaño normal. Catéter de quimioterapia subclavio izquierdo con extremo distal en vena cava superior.

Impresión diagnóstica:
Control Ca cervico uterino sin evidencias de diseminación toráxica.